Informe de TC de tórax

Hallazgos:
Se logra adecuada opacificacion de arteria pulmonar y sus ramas segmentarias. No se observan defectos de llene luminales sugerentes de trombos. Arteria pulmonar de calibre normal (22 mm) a nivel de la bifurcación. Cámaras cardiacas de tamaño normal, sin desviación septal y con relación VD/VI menor a 1. Grandes vasos mediastínicos de trayecto y calibre normal. Tráquea permeable. Disminución de calibre de bronquio derecho de origen extrínseco, secundario a conglomerado de adenopatias subcarinales e hiliares. Engrosamiento pleural derecho irregular y nodular difuso, con leve derrame, asociado a atelectasia del parénquima pulmonar ipsilateral, que respeta solo parcialmente el lóbulo superior derecho. No se logra reconocer la masa del lóbulo medio dentro de la nodularidad pleural, que impresiona de mayor extensión, comprometiendo en la actualidad a la pared torácica y arcos costales de este lado. Engrosamiento septal del aspecto anterior de segmentos basales del lóbulo inferior derecho. Nódulo mal definido, con broncograma aéreo, de 11 mm en el segmento anterior del lóbulo superior izquierdo. Nódulo sólido de 7 mm, en el segmento apicoposterior del lóbulo superior izquierdo.

Impresión:
Examen sin evidencia de tromboembolismo pulmonar. Difuso engrosamiento pleural derecho de aspecto neoplásico de mayor cuantía, comprometiendo pared torácica y arcos costales. Leve derrame pleural derecho. Compresión extrínseca de bronquio derecho Signos de linfangitis carcinomatosa de lóbulo inferior derecho. Resto del examen sin variaciones significativas.